TC DE TÓRAX
ANTECEDENTES CLÍNICOS: Obs masa abdominal.
HALLAZGOS: Tráquea y bronquios permeables, de calibre normal. Parénquima pulmonar sin focos de condensación. Nódulo de 6 mm en el lóbulo superior derecho (imagen 36). No se observa derrame pleural. Grandes vasos mediastino de trayecto y calibre conservado. Corazón de tamaño normal. No se observan linfonodos hiliares o mediastínicos aumentados de tamaño. Pequeño nódulo tiroideo izquierdo de 12 mm. No se identifican lesiones óseas.
IMPRESIÓN DIAGNÓSTICA: Pequeño nódulo pulmonar derecho de naturaleza indeterminada. Nódulo tiroideo izquierdo.